Informe de TC de tórax
Descripción de hallazgos: Vía aérea central permeable. Extensas opacidades en vidrio esmerilado, algunas de ellas con engrosamiento septal y morfología en empedrado, de distribución periférica y, en menor grado, peribroncovasculares. Se asocian a pequeños focos de condensación en los lóbulos inferiores. Algunas bronquielectasias por tracción y pequeños quistes subpleurales más evidentes en segmentos superiores de lóbulos inferiores. Trazas de enfisema centroacinar. Superficies pleurales y pericardio sin alteraciones. Corazón de tamaño normal. Grandes vasos mediastínicos de trayecto y calibre normal. Adenopatía subcarinal de 12 mm, de aspecto reactivo. Lesión hipodensa de bordes mal definidos en el segmento II hepático de aproximadamente 20 mm. Disminución de la densidad hepática. No se observa lesiones óseas de aspecto agresivo. Marcados cambios degenerativos multisegmentarios de la columna vertebral.
Impresión: Hallazgos altamente sugerentes de neumonía por COVID-19. Leve enfisema pulmonar. Lesión focal hepática que se sugiere caracterizar con examen contrastado. Esteatosis hepática difusa.